Informe de TC de tórax

Hallazgos:
Examen limitado por presencia artefacto de movimiento. Tráquea y bronquios principales permeables. Múltiples focos bilaterales en vidrio esmerilado asociado a engrosamiento septal, de disposición principalmente peribroncovascular, que son más evidentes en los lóbulos superiores, de aspecto inflamatorio - infeccioso. Derrame pleural bilateral, moderado derecha y leve a izquierda. No se observa derrame pericárdico. Corazón de tamaño aumentado. Leve dilatación del tronco arteria pulmonar, que mide 32 mm. El resto de los grandes vasos mediastínicos de trayecto y calibre normales. No se observan linfonodos mediastínicos mayores a 10 mm. Nódulos tiroideos bilaterales, de hasta 10 mm a derecha. Fractura por aplastamiento con acuñamiento anterior del cuerpo vertebral T6. Incidentalmente se observa nódulo renal derecho de aspecto quístico de 20 mm.

Impresión diagnóstica:
Múltiples focos bilaterales en vidrio esmerilado de predominio en los lóbulos superiores, de aspecto inflamatorio - infeccioso. Derrame pleural bilateral, moderado a derecha y leve a izquierda. Leve dilatación del tronco de la arteria pulmonar. Nódulos tiroideos bilaterales, que sugiere estudiar dirigidamente. Fractura por aplastamiento del cuerpo vertebral T6.